TOMOGRAFÍA COMPUTADA DE TÓRAX
HALLAZGOS: Árbol tráqueo bronquial principal permeable. Nódulos centro acinares e imágenes quísticas aisladas, de ubicación predominantemente en los segmentos superiores. Área de vidrio esmerilado en el segmento apical del lóbulo superior derecho. Engrosamiento de las paredes bronquiales. Nódulos en árbol en brote en la lingula y segmento superior del lobulo inferior derecho. Corazón de características habituales. Aorta de trayecto y calibre habitual; con calcificaciones parietales. Se identifican algunos linfonodos prominentes de hasta 10 mm en la ventana aorto pulmonar. Mínimo derrame pericárdico. Aumento de tamaño difuso de la tiroides con aspecto pseudo-nodular, asociado a algunas adenopatías cervicales adyacentes. Foco de esclerosis del cuerpo vertebral de T12, de carácter inespecífico.
IMPRESIÓN DIAGNÓSTICA: Extenso enfisema pulmonar centro acinar de predominio apical. Nódulos centro lobulillares e imágenes quísticas aisladas, de predominio en segmentos superiores, hallazgos que pudiesen estar en contexto de Histiocitos de células de Langerhans. Los focos de árbol en brote sugiere un proceso infeccioso de la vía aérea pequeña asociado. Bocio difuso.